Descripción de hallazgos: Vía aérea central permeable. Engrosamiento difuso de las paredes bronquiales. Secreciones en el bronquio principal izquierdo. No se identifican focos de condensación ni nódulos pulmonares sospechosos. Algunos nódulos calcificados, benignos. Superficies pleurales y pericardio sin alteraciones. Corazón de tamaño normal. Ateromatosis coronaria. Dilatación del tronco de arteria pulmonar, mide 36 mm. Resto de los grandes vasos mediastínicos de trayecto y calibre conservado. Ateromatosis del arco aórtico y vasos supraaórticos. No se identifica linfonodos mediastínicos aumentados de tamaño. Algunos linfonodos calcificados. Esqueleto óseo torácico sin lesiones de aspecto agresivo. Secuelas de fracturas costales anteriores derechas. Muy pequeña hernia hiatal por deslizamiento. Hernia diafragmática anterior con contenido adiposo.
Impresión: Dilatación del tronco de la arteria pulmonar, sugerente de hipertensión pulmonar. Ateromatosis aortocoronaria. Pequeña hernia hiatal.